Informe de TC de tórax
Hallazgos: Árbol traqueo-bronquial principal permeable. Se ha retirado tubo traqueal. Pequeño foco de relleno alveolar en el segmento basal posterior del lóbulo inferior izquierdo. Persisten algunas opacidades en vidrio esmerilado del lóbulo medio y lóbulo superior izquierdo, sin cambios significativos. Derrame pleural derecho loculado, de leve menor cuantía. El derrame pleural izquierdo disminuido significativamente, actualmente es laminar. Atelectasias subsegmentarias bibsales. Corazón de tamaño normal. No se observa derrame pericárdico. Grandes vasos mediastínicos de trayecto y calibre normal. Calcificaciones parietales aorticas. No se observa linfonodos mediastínicos aumentados de tamaño. Esqueleto torácico sin lesiones traumáticas o destructivas. Catéteres pig tail con extremo distal en ambas regiones basales de los hemitórax. Vía venosa central yugular izquierda con extremo distal en vena cava superior. Sonda enteral avanzada a abdomen.
Impresión: Moderado derrame pleural derecho loculado. Derrame pleural laminar a izquierda. Ateromatosis aórtica.